INFORME DE TC DE TÓRAX
HALLAZGOS: Árbol tráqueo-bronquial principal permeable. Pulmones adecuadamente insuflados, sin imágenes de condensación. Pequeño nódulo de densidad cálcica de 2 mm de diámetro ubicado en el segmento basal posterior del lóbulo inferior derecho de aspecto benigno. Mínimo enfisema paraseptal bilateral. Superficies pleurales y pericardio sin alteraciones. Corazón de tamaño normal. Grandes vasos mediastínicos de trayecto y calibre normales, permeables. No se observan linfonodos mediastínicos aumentados de tamaño. Esqueleto torácico sin lesiones traumáticas ni infiltrativas evidentes. Pequeña hernia hiatal por deslizamiento.
IMPRESIÓN: Pequeña hernia hiatal por deslizamiento. Resto sin otros hallazgos de significado patológico.